TC de tórax

Descripción de hallazgos:
Árbol traqueo-bronquial principal permeable. Engrosamiento bronquial y bronquiectasias arrosariadas en el lóbulo superior y lóbulo inferior derecho. Persisten densidades irregulares apicales bilaterales, con calcificaciones a derecha y atelectasia parcial del segmento posterior del LSD. Finas bandas atelectásicas subsegmentarias bibasales. El nódulo sólido en el segmento superior del LID se encuentra de discreto menor tamaño, de hasta 4 mm de diámetro mayor (imagen 79/). Persisten otros nódulos en el mismo segmento, principalmente subpleurales, sin variaciones significativas. Granulomas calcificados en el segmento anterior del LSD. Han aparecido dos pequeños nódulos en vidrio esmerilado menores a 2 mm en el segmento ápico-posterior del LSI. (imagen 53 y 77). Patrón de atenuación en mosaico bilateral con áreas de menor densidad menor vascularización compatible con obstrucción de la vía aérea distal. No se observan focos de condensación. No se observa engrosamiento ni derrame pleural. Tampoco signos de neumotórax. Corazón de tamaño normal. Leve derrame pericárdico. Grandes vasos mediastínicos de trayecto y calibre normales. Ateromatosis calcificada de la aorta abdominal. Estabilidad de los linfonodos calcificados en el mediastino. No se identifican adenopatías hiliares ni mediastínicas. Parrilla costal sin lesiones traumáticas ni infiltrativas evidentes.

Impresión:
Imágenes de aspecto cicatricial hacia ambas regiones apicales, con calcificaciones a derecha y atelectasia parcial del LSD, sin variaciones significativas. Bronquiectasias de predominio derecho. Signos de obstrucción de la vía aérea distal. Nódulos en el LID sin cambios. Ateromatosis calcificada de la aorta abdominal.